Descripción de hallazgos:
Vía aérea principal permeable, intubación monobronquial derecha. El compromiso pulmonar multifocal extenso similar en cuantía, pero el vidrio esmerilado ha evolucionado a focos de condensación peribroncovasculares y periféricos en la regiones anteriores de los lóbulos superiores, lóbulo medio y lóbulos inferiores asociado a discreta dilatación bronquial. No ha aparecido neumotórax ni derrame pleural. Sonda enteral avanzada a abdomen. Catéter central periférico izquierdo con extremo distal en vena braquiocefálica izquierda. Corazón y vasos del mediastino sin cambios. Primer arco costal derecho hipoplásico. No se observaron adenopatías. Resto del examen sin nuevos hallazgos que consignar.